Tomografía computada de tórax
Descripción de hallazgos: Árbol traqueo bronquial principal permeable. Signos de lobectomía inferior izquierda, sin evidencias de recidiva en el muñón. Persisten nódulos de hasta 3 mm en el segmento anterior del lóbulo superior derecho y en el segmento anterior del lóbulo superior izquierdo (imagen 68 y 69, serie 1 respectivamente), sin cambios con respecto a examen previo. Nódulo calcificado de 3 mm en el segmento basal posterior del lóbulo inferior derecho, benigno, sin cambios. No se observa nuevos nódulos. Superficies pleurales y pericardio sin alteraciones. No se observa derrame pleural ni neumotórax. Corazón de tamaño normal. No se observa linfonodos mediastínicos aumentados de tamaño. Esqueleto torácico sin lesiones traumáticas ni infiltrativas evidentes. Tiroides heterogénea, sin cambios.
Impresión: Pequeños nódulos pulmonares bilaterales indeterminados, sin cambios. Cambios post quirúrgicos de lobectomía inferior izquierda.